Hallazgos:
Grandes vasos mediastínicos de trayecto y calibre conservados, en especial no se identifica segmentos estenóticos ni trombos. Ateromatosis cálcica a nivel del arco aórtico. Ateromatosis cálcica de troncos supraaórticos. No se observa defectos de llene en el árbol arterial pulmonar compatibles con trombos. Tronco de la arteria pulmonar mide 23 mm. Cámaras cardíacas de tamaño conservado con relación VD/DI menor a 1. No se observan adenopatías mediastínicas. Linfonodos hiliares derechos calcificados. Superficies pleurales y pericardio sin alteraciones. Árbol traqueo-bronquial principal permeables. Tenues opacidades reticulares lineales periféricas en los zonas posteriores, que podría estar en contexto de hipoinsuflación pulmonar. No se observan focos de condensación ni nódulos sospechosos. Esqueleto torácico sin lesiones traumáticas ni infiltrativas.

Impresión diagnóstica:
Examen sin evidencias de trombosis venosa. Ateromatosis cálcica aórtica y troncos supraaórticos.